TC de tórax

Hallazgos:
Examen técnicamente limitado por artefacto de movimiento. Tráquea y bronquios principales permeables. Focos de relleno alveolar parcheados nodulares bilaterales mayor a derecha. Engrosamiento septal difuso liso, con algunas áreas de atenuación en vidrio esmerilado, mayor a derecha. Persiste atelectasia pasiva del lóbulo inferior izquierdo y lingular. Persiste moderado derrame pleural izquierdo, de discreta menor cuantía que en examen previo, con signos de loculación y engrosamiento pleural irregular, hasta 7 mm. Ha aparecido derrame pleural moderado a severo a derecha, con compormiso intracisural, sin signos de loculación. Corazón de tamaño normal. Leve derrame pericárdico. Grandes vasos mediastínicos de calibre y trayecto conservado. Reservorio de quimioterapia en pared toráxica derecha alta con extremo distal en aurícula derecha. No se observan linfonodos mediastínicos aumentados de tamaño. Esqueleto torácico sin lesiones infiltrativas ni traumáticas evidentes.

Impresión diagnóstica:
Signos de linfangitis carcinomatosa, no visible en examen previo Focos de relleno alveolar bilateral mayor a derecha. Puede estar en el contexto de un cuadro inflamatorio-infeccioso. Moderado a severo derrame pleural derecho, no visible en examen previo. Derrame pleural izquierdo, con signos de loculación, y engrosamiento pleural irregular a izquierda, sugerente de compromiso pleural neoplásico a este nivel, de discreta menor cuantía.